Tomografía computada de tórax

Hallazgos:
Árbol traqueo-bronquial principal permeable. No se observa focos de condensación ni nódulos sospechosos. Superficies pleurales y pericardio sin alteraciones. Corazón de tamaño normal. Grandes vasos mediastínicos de trayecto y calibre conservados. Aumento en número y tamaño de linfonodos mediastínicos, en particular algunos prevasculares y paratraqueales inferiores derechos, miden hasta 10 mm. Linfonodo epicardiofrénico derecho de similar tamaño que en examen previo. Esqueleto torácico sin lesiones óseas destructivas. Nódulo tiroideo izquierdo hipodenso, de 4 mm.

Impresión diagnóstica:
Aumento en número y tamaño de los linfonodos mediastínicos. Linfonodo epicardiofrénico derecho, sin cambios. Resto del estudio sin nuevos hallazgos.